TC de tórax
Hallazgos: Aorta torácica de calibre y trayecto conservados en todos sus segmentos. No se observa ductus permeable. Tronco de la arteria pulmonar de 30 mm de diámetro. Se identifica defectos de llene intraluminales centrales, con dilatación de éstos, compatibles con trombos agudos en arterias pulmonares segmentarias hacia los lóbulos inferiores y en rama subsegmentaria apical del lóbulo superior derecho, ausentes en estudio previo. Persisten defectos de llene con disminución de calibre hacia distal en el segmento medial del lóbulo medio y segmento anterior del lóbulo superior izquierdo, visibles desde 2015. Arterias bronquiales dilatadas, emergen desde un tronco común en la aorta descendente proximal, miden hasta 3.5 mm. Aumento de tamaño del ventrículo derecho, mide 47 mm de diámetro y relación VD/VI mayor de 1. Laminar derrame pericárdico. Linfonodos mediastínicos de tamaño normal. Superficies pleurales sin alteraciones. Árbol traqueo-bronquial principal permeable. Pulmones levemente hipoinsuflados, sin imágenes de condensación ni nódulos mayores a 3mm. Opacidad en vidrio esmerilado en zonas de declive probablemente por hipoinsuflación. Tenue mosaico de perfusión bilateral, con menor calibre de los vasos hacia lóbulos inferiores. Esqueleto torácico sin lesiones infiltrativas.
Impresión: Tromboembolismo pulmonar crónico reagudizado, asociado a signos de hipertensión pulmonar. Dilatación de arterias bronquiales.